Informe de TC de tórax

Hallazgos:
Examen técnicamente adecuado, con buena opacificación de la arteria pulmonar y sus ramas. No se observan defectos de llene en el árbol arterial pulmonar compatibles con trombos. Tronco de la arteria pulmonar de 31 mm de diámetro. Cámaras cardiacas de tamaño aumentado globalmente, de predominio auricular mayor a derecha, con relación VD/VI < 1. Prótesis metálica valvular mitral. Calcificaciones en válvula aortica. Ateromatosis calcificada aórtica y coronaria. Grandes vasos mediastínicos de trayecto habitual. La aorta ascendente mide 34 mm y aorta descendente 33 mm. Se observan algunos linfonodos mediastínicos aumentados de tamaño subcarinales e hiliares derechos. Superficies pleurales y pericardio sin alteraciones. Árbol traqueo-bronquial principal permeable. Pulmones parcialmente insuflados, sin imágenes de condensación ni nódulos mayores a 4 mm. Bandas atelectásicas subsegmentarias bi-basales. Esqueleto torácico sin lesiones óseas destructivas. Se observa dilatación de la vena cava inferior y venas hepáticas. Signos de daño hepático crónico.

Impresión:
Examen sin evidencias de tromboembolismo pulmonar. Cardiomegalia de predominio auricular. Aumento de diámetro de la arteria pulmonar. Dilatación de aorta descendente. Dilatación de vena cava inferior y venas hepática. Prótesis valvular mitral. Calcificaciones en válvula aórtica. Bandas atelectásicas subsegmentarias bi-basales. Ateromatosis calcificada aórtica y coronaria. Signos de daño hepático crónico.